TOMOGRAFÍA COMPUTADA DE TÓRAX
DESCRIPCIÓN DE HALLAZGOS: Persiste el leve derrame pleural derecho y condensación subpleural en el lóbulo medio y lóbulo inferior, sin cambios significativos al comparar con estudio previo. Disminución de volumen del lóbulo inferior. Escasas imágenes de enfisema paraseptal en la región superior de ambos pulmones, mayor a derecha. No se observan nódulos pulmonares. Grandes vasos de calibre normal. Ateromatosis aórtica y de arterias coronarias. Corazón de tamaño normal. No se observan linfonodos hiliares o mediastínicos aumentados de tamaño.
IMPRESIÓN: Leve derrame pleural derecho y condensación subpleural, sin cambios significativos al comparar con estudio previo de marzo de 2010.